Hallazgos: Vía aérea principal permeable. Enfisema paraseptal substancial y trazas de centroacinar. Nódulo basal superior derecho de leve mayor tamaño mide 5 mm (previo 3 mm) (imagen 209). Nódulos apicales derechos han disminuido levemente de tamaño y con morfología poligonal actual, uno mide 4 mm (imagen 92) y otro 2 mm (imagen 96). Nódulo sólido basal posterior derecho de 14 mm (imagen 258) y basal superior izquierdo de 5 mm (imagen 172) sin cambios. En este estudio no es evidente pequeño nódulo basal anterior derecho visible previamente. No se observa focos de condensación. Bandas parequimatosas, tenue retículo y bronquielectasias periféricas en língula y LII, de leve mayor extensión. Superficies pleurales sin alteraciones. Corazón de tamaño normal. Pericardio fino. Grandes vasos mediastínicos de trayecto y calibre normal. Ateromatosis aórtica y supraaórtica. No se observa linfonodos mediastínicos mayores de 10 mm. Esqueleto torácico sin lesiones óseas de aspecto agresivo. Acuñamiento anterior del cuerpo vertebral T5 sin cambios.
Impresión: Nódulos pulmonares bilaterales, uno de leve mayor tamaño y el resto de igual o menor tamaño. Algunos cambios fibróticos basales izquierdos de leve mayor extensión. Resto sin cambios significativos que consignar.